Descripción de hallazgos: Árbol tráqueo-bronquial principal permeable. Grandes vasos mediastínicos de trayecto y calibre normal. Pulmones bien insuflados, sin sombras de condensación ni nódulos. No se observa derrame pleural. Linfonodos de aproximadamente 8 mm de diámetro en la ventana aortopulmonar y paratraqueales inferiores derechos., sin variaciones con respecto a examen previo. Corazón de tamaño normal. Esófago-yeyuno anastomosis.
Impresión: Examen sin hallazgos sugerentes de diseminación intratoracica de su enfermedad de base.